TC DE TÓRAX
ANTECEDENTES: Cáncer de mama izquierda, etapificación.
DESCRIPCIÓN DE HALLAZGOS: Vía aérea principal permeable. No se observa focos de condensación ni nódulos de carácter sospechoso. Escasa opacidades reticulares subpleurales en el lóbulo superior izquierdo, posiblemente secundarias a tratamiento de la lesión mamaria. Pequeña imagen quística aérea en el segmento superior del lóbulo inferior derecho, inespecífica. No se observa derrame pleural ni engrosamientos pleurales. Grandes vasos mediastínicos permeables y de calibre conservado. Corazón de tamaño algo aumentado, por dilatación de la aurícula izquierda. Calcificaciones en arterias coronarias. No se observa derrame pericárdico. No se identifica adenopatías mediastínicas, hiliares ni axilares, tampoco en las cadenas mamarias. Reservorio subcutáneo pectoral derecho, con extremo distal de catéter en vena cava superior. No se observa lesiones óseas destructivas o traumáticas. Aumento de tamaño de la glándula tiroides, especialmente del lóbulo derecho, con algunos nódulos hipodensos bilaterales. Pequeña hernia hiatal por deslizamiento. Signos de mastectomía izquierda.
IMPRESIÓN DIAGNÓSTICA: Sin evidencias de diseminación secundaria. Ateromatosis coronaria. Bocio nodular. Pequeña hernia hiatal.